INFORME DE TC DE TÓRAX

ANTECEDENTES CLÍNICOS:
Enfisema. Fibrosis. HIV. No se cuenta con exámenes previos para comparar.

HALLAZGOS:
Tráquea y bronquios permeables, de calibre normal. Enfisema pulmonar centrolobulillar y paraseptal mayor de la regiones medias y superiores. Opacidades lineales bilaterales de predominio subpleural y periférico asociado a leve aumento atenuación en vidrio esmerilado en esta misma zonas. Estas opacidades son algo más confluentes en los lóbulos superiores y en la periferia del pulmón derecho. Leve dilatación bronquial asociada. No se observan focos de condensación ni nódulos sospechosos. Superficies pleurales normales. Grandes vasos del mediastino de trayecto y calibre normal. Placas de calcio la pared aórtica. Corazón de tamaño normal. No se observan linfonodos mediastínicos o hiliares aumentados de tamaño. Linfonodos calcificados, la de mayor tamaño paratraqueal e hiliar derechos. No se observan lesiones óseas.

IMPRESIÓN DIAGNÓSTICA:
Enfisema pulmonar moderado. Las opacidades pulmonares periféricas descritas pueden corresponder a lesiones residuales de un proceso pulmonar previo y/o estar en contexto de una enfermedad intersticial. Aterosclerosis aórtica.